TC de tórax
Hallazgos: Árbol traqueobronquial principal permeable. Foco de condensación del segmento posterior del lóbulo superior derecho de 16 mm, asociado a distorsión de la arquitectura pulmonar. Extensa consolidación posterior de los lóbulos inferiores, mayor a derecha, asociadas a bronquiectasias cilíndricas y distorsión de la arquitectura pulmonar de ambas bases. Pequeños nódulos sólidos de 2 mm y 3 mm del segmento anterior del lóbulo superior derecho (Serie 2, Imagen 95) y del segmento apicoposterior (Serie 2, Imagen 66). Trazas de enfisema centrolobulillar. Corazón de tamaño normal. Presenta calcificación de los planos valvulares aórticos. Grandes vasos mediastínicos de trayecto y calibre normal. Placas de ateroma calcificadas del arco aórtico y aorta descendente. Vía venosa central subclavia derecha con extremo en atrio derecho. Esófago dilatado. No se observan linfonodos mediastínicos aumentados de tamaño. Esqueleto torácico sin lesiones traumáticas ni destructivas. Cambios degenerativos de la columna dorsal. Botón de gastrostomía en epigastrio. Litiasis no obstructivas bilaterales en los grupos caliciarios superior derecho y medio izquierdo.
Impresión: Focos de condensación en lóbulo superior e inferior derecho, asociado a distorsión de la arquitectura pulmonar lo que sugiere organización. Bronquiectasias cilíndricas en lóbulos inferiores. Ateromatosis aórtica. Esclerosis calcificada leve de la valvula aortica.